Tomografía computada de tórax

Hallazgos:
Arbol tráqueo bronquial de calibre normal, permeable. Aorta torácica y arteria pulmonar de calibre normales. Existe cateter de quimiotereapia ingresando por vena subclavía izquierda con extremo a nivel de vena cava superior. No se observa linfonodos mediastínicos aumentados de tamaño. Campos pulmonares adecuadamente expandidos, existe imágenes de condensación a nivel de la língula y de los segmentos basales izquierdos en menor medida, con área hipodensa a nivel de la língula sugerente de necrosis, en comparación a examen previo no se observa loculación del derrame, siendo este de leve cuantia a izquierda. En segmentos basales derechos y lóbulo medio se observan opacidades centro lobulillares, sugerentes de exudado de vía aérea periférica. Imagen de atelectasia basal izquierda. Corazón es de tamaño normal, con leve derrame pericardico.

Impresión diagnóstica:
Condensación de língula con área sugerente de necrosis y de lóbulos basales izquierdos, asociado a imágenes de relleno alveolar de lóbulo medio que puede estar en el contexto de un proceso infeccioso. Leve derrame pleural izquierdo Leve derrame pericardico.